TC DE TÓRAX
HALLAZGOS: Examen técnicamente adecuado, con buena opacificación de la arteria pulmonar y sus ramas. No se observan defectos de llene en el árbol arterial pulmonar compatibles con trombos. Tronco de la arteria pulmonar de 26 mm de diámetro. Cámaras cardiacas de tamaño conservado, con relación VD/VI < 1. Moderado - severo derrame pericárdico. Oclusión de tronco braquiocefálico izquierdo y estenosis de 4 mm en vena cava superior en su tercio cefálico, asociado a circulación colateral en pared torácica y cervical izquierda. Resto de los grandes vasos mediastínicos sin alteraciones. No se observan linfonodos mediastínicos aumentados de tamaño. Mínimo derrame pleural derecho. No se identifica derrame pleural a izquierda. Árbol traqueo-bronquial principal permeable. Tubo endotraqueal con extremo distal hacia bronquio fuente derecho. Atelectasias subsegmentarias bibasales. No se identifican imágenes de condensación ni nódulos mayores de 6 mm. Ascenso del hemidiafragma izquierdo. Suturas metálicas esternales, la primera discontinua. Cambios postquirúrgicos cervicales y mediastínicos. Esqueleto torácico sin lesiones.
IMPRESIÓN: Examen sin evidencias de tromboembolismo pulmonar. Moderado - severo derrame pericárdico. Intubación monobronquial derecha. Oclusión de tronco braquiocefálico izquierdo y estenosis en vena cava superior, asociado a formación de circulación colateral. Cambios postquirúrgicos cervicales y mediastínicos.